Tomografía computada de tórax

Descripción de hallazgos:
Examen técnicamente adecuado, con buena opacificación del tronco pulmonar y sus ramas. No se observan defectos de llene sugerentes de trombos. Aumento de tamaño del VI, con relación VD/VI menor a 1. Válvula aórtica protésica. No se observa derrame pericárdico. Calcificaciones de las arterias coronarias. Grandes vasos mediastínicos de trayecto y calibre habitual. El tronco de la arteria pulmonar mide 23 mm. Placas de ateroma parcialmente calcificadas en aorta y troncos supra aórticos. Adenopatía de 11 mm paratraqueal superior izquierda. Adenopatía hiliar derecha de 13 mm. Vía aérea central permeable. Engrosamiento peribronquial de predominio axial. Moderado derrame pleural izquierdo con un catéter multipropósito en el receso costofrénico posterior, asociado a irregularidad de la superficie pleural en el aspecto posterior del lóbulo superior izquierdo, parcialmente caracterizable en esta fase angiográfica. Se asocia a atelectasia prácticamente completa del lóbulo inferior izquierdo y parcial de la língula y segmento apicoposterior del lóbulo superior izquierdo. En el segmento lateral del lóbulo medio se identifican dos nódulos sólidos, de bordes espiculados, que miden 9 de y 5 mm (imágenes 128 y 134). Catéter venoso epicutáneo derecho con extremo distal en unión cavo atrial. Alambres de cerclaje esternales continuos. No se observan lesiones óseas destructivas.

Impresión:
Examen negativo para tromboembolismo pulmonar. Moderado derrame pleural izquierdo con irregularidad de la superficie pleural parcialmente caracterizable Adenopatías paratraqueal superior izquierda e hiliar derecha Nódulos sólidos en el lóbulo medio, insepecíficos Aumento de tamaño del VI, probablemente contexto de estenosis aórtico operada. Ateromatosis aortocoronaria y de troncos supraaórticos.